TC DE TÓRAX
DESCRIPCIÓN DE HALLAZGOS: Vía aérea principal permeable, con impactaciones mucosas no obstructivas en los bronquios lobar superior derecho y lingular. Pequeño foco de condensación periférico en el segmento anterior del lóbulo superior izquierdo, sin cambios. Engrosamiento septal, tenue vidrio esmerilado y bandas parenquimatosas basales bilaterales, mayores a izquierda, posiblemente, sin variaciones significativas. No se identifican otros focos de condensación ni nódulos pulmonares sospechosos. Mínimo derrame pericárdico, sin cambios. No se identifica derrame pleural. Corazón de tamaño normal. Grandes vasos mediastínicos de trayecto y calibre normales. Colaterales venosas en la pared torácica a izquierda. Estabilidad de tamaño de linfonodos mediastínicos, el mayor se ubica en el grupo paratraqueal inferior izquierdo, mide 10 mm. Tenues lesiones escleróticas vertebrales y esternales, sin cambios. No se identifica aparición de nuevas lesiones óseas. Pequeño nódulo sólido mamario derecho, sin cambios. Reservorio de quimioterapia en región pectoral derecha con extremo distal de su catéter en vena cava superior.
IMPRESIÓN: Control de cáncer gástrico, sin cambios significativos respecto a estudio previo.